TOMOGRAFÍA COMPUTADA DE TÓRAX
DESCRIPCIÓN DE HALLAZGOS: Los nódulos pulmonares no presentan cambios de morfología ni tamaño. El nódulo de mayor diámetro a derecha se ubica en el lóbulo medio mide 6 mm. y a izquierda en el segmento antero medial mide 5 mm. Superficies pleurales normales. Grandes vasos de configuración y calibre normal. Corazón de tamaño normal. Linfonodos mediastínicos sin alteración.
IMPRESIÓN DIAGNÓSTICA: Nódulos pulmonares bilaterales sin cambios al comparar con estudio previo.